TOMOGRAFÍA COMPUTADA DE TÓRAX
HALLAZGOS: Traquea y bronquios fuentes de trayecto y calibre conservado, permeables No se identifican adenopatías, mediastínicas, hiliares ni axilares. Corazón y grandes vasos sin alteraciones, salvo algunas placas calcificadas en el arco aortico.. No hay signos de derrame pericárdico. Leve dilatación del esófago. Volúmenes pulmonares conservados, sin imágenes de condensación, ni masas. Nódulo de 4 mm de diámetro en el segmento basal posterior del lobulo inferior izquierdo. Nódulo de 2 mm en el segmento lateral del lobulo medio. Pequeño nódulo calcificado de 3 mm en segmento basal lateral de lóbulo inferior derecho. No hay signos de derrame pleural ni neumotórax. No se observa alteraciones óseas. Incidentalmente, en lóbulo tiroideo derecho se observa nódulo hipodenso de 9 mm.
IMPRESIÓN DIAGNÓSTICA: Pequeños nódulos pulmonares de naturaleza indeterminada y uno calcificado compatible con granuloma residual. Nódulo tiroideo derecho.